Informe de TC de tórax

Hallazgos:
Árbol tráqueo-bronquial principal permeable. En el parénquima pulmonar no observo nódulos, focos de condensación ni signos de compromiso intersticial. Derrame pleural en muy escasa cuantía en seno costofrénico derecho. Estructuras vasculares mediastínicas son de calibre normal. No observo adenopatías mediastínicas. Corazón de tamaño normal. No hay derrame ni calcificación pericárdica.

Impresión:
Mínimo derrame pleural derecho.